Hallazgos: Árbol traqueo-bronquial principal permeable. Moderado neumotórax derecho. Leve derrame pleural bilateral, mayor a derecha. Atelectasia completa del lóbulo inferior derecho y parcial de los lóbulos inferior izquierdo y medio. Neumomediastino leve. Enfisema de partes blandas cervical bilateral, moderado a derecha y leve a izquierda, y extenso en relación a partes blandas de pared torácica derecha. Escasas opacidades bilaterales en vidrio esmerilado, inespecíficas. No se observa imágenes de condensación ni nódulos mayores a 4 mm. Corazón de tamaño normal. Placas cálcicas de vasos coronarios. Pericardio sin alteración evidente. Ateromatosis cálcica en cayado, aorta descendente y vasos supraaórticos. Linfoadenopatías paracardíacas derechas, de 11 y 8 mm. No se observa linfonodos mediastínicos ni axilares aumentados de tamaño. Esqueleto torácico sin lesiones traumáticas ni infiltrativas evidentes. Cambios degenerativos de columna lumbar. Catéter yugular derecho con extremo distal en vena cava superior.
Impresión diagnóstica: Moderado neumotórax derecho. Leve derrame pleural bilateral. Atelectasia completa de LID y parcial de LII y LM. Enfisema de partes blandas cervical bilateral y de pared torácica derecha. Leve neumomediastino. Linfoadenopatías paracardíacas derechas. Ateromatosis cálcica aorto-coronaria y de vasos supraaórticos.